Informe de TC de tórax
Hallazgos: Árbol traqueo-bronquial principal permeable. Pulmones sin imágenes de condensación ni nódulos sospechosos. Fenómenos hipoventilatorios subpleurales dorsales en ambos lóbulos inferiores. Opacidades reticulares en la región posterior del lóbulo inferior derecho. Superficies pleurales y pericardio sin alteraciones. Corazón de tamaño normal. Grandes vasos mediastínicos de trayecto y calibre normales. No se observan linfonodos mediastínicos aumentados de tamaño. Fracturas del arco posterior de la primera costilla, y arcos laterales de la quinta a séptima costillas izquierda, sin desplazamiento significativo.
Impresión: Fracturas costales de la primera, quinta, sexta y séptima costillas izquierdas. Opacidades reticulares periféricas del lóbulo inferior derecho, inespecíficas.